Descripción de hallazgos:
Árbol traqueo-bronquial principal permeable. Nódulos centrolobulillares en los segmentos basales posteriores de los lóbulos inferiores, de predominio a derecha, la mayoría conformando un patrón de "árbol en brote" y algunas opacidades en vidrio esmerilado asociadas. No se identifica focos de condensación ni nódulos de carácter sospechoso. No se identifica derrame pleural, pericárdico ni neumotórax. Corazón de tamaño normal. Grandes vasos mediastínicos de trayecto y calibre normales. No se observa linfonodos mediastínicos aumentados de tamaño. Esqueleto torácico sin lesiones traumáticas ni infiltrativas evidentes.

Impresión diagnóstica:
Signos de bronquiolitis infecciosa de lóbulos inferiores, de predominio derecho.